TC DE TÓRAX

HALLAZGOS:
Examen técnicamente adecuado, con buena opacificación de la arteria pulmonar y sus ramas. Se identifica un defecto de llene en la rama interlobar derecha de la arteria pulmonar y en las ramas para los segmentos basales posterior y lateral del LII, compatibles con trombos. Tronco de la arteria pulmonar de 27 mm de diámetro. Cámaras cardiacas de tamaño conservado, con relación VD/VI < 1. Grandes vasos mediastínicos sin alteraciones. No se observan linfonodos mediastínicos aumentados de tamaño. Leve derrame pleural bilateral mayor a izquierda, con pequeños focos de condensación atelectásicos. Pericardio sin alteraciones. Árbol traqueo-bronquial principal permeable. Atelectasia en el segmento superior del LID. Condensación-atelectasia bibasal, mayor a izquierda. Esqueleto torácico sin lesiones.

IMPRESIÓN DIAGNÓSTICA:
Signos de tromboembolismo pulmonar de la arteria interlobar derecha y de ramas para los segmentos basales posterior y lateral del LII. Leve derrame pleural bilateral mayor a izquierda. Condensación -atelectasia bibasal, mayor a izquierda